Hallazgos:
Examen con artefacto de movimiento respiratorio. Traquea y bronquios principales permeables. Pulmones hipoinsuflados. No se observan imágenes de condensación ni nódulos sospechosos. No se observa derrame pleural. Bandas atelectásicas en lóbulo medio y basales izquierdas. Corazón aumentado de tamaño. Pericardio sin lesiones. Dilatación del tronco de la arteria pulmonar, mide 36 mm. aorta toracica de trayecto y calibre normal, con calcificacion del arco. Placas ateromatosas calcificadas aórticas y en plano valvular aórtico. No se observan linfonodos mediastínicos aumentados de tamaño.

Impresión:
Sugerente de hipertensión pulmonar. Ateromatosis aórtica.